TC DE TÓRAX
HALLAZGOS: Árbol traqueo bronquial principal permeable. No se evidencia focos de condensación pulmonar. En la periferia del segmento anterior del lóbulo superior izquierdo persiste una imagen nodular en vidrio esmerilado de 4 mm de diámetro, sin cambios en relación a TC de tórax del 2009 No se evidencia derrame pleural ni neumotórax. Grandes vasos mediastínicos de calibre y trayecto conservado. No se evidencias linfonodos mediastínicos ni hiliares aumentados de tamaño. Corazón de tamaño conservado.
IMPRESIÓN: Pequeño nódulo en lóbulo superior izquierdo sin cambios en relación a examen previo.